TC de tórax

Hallazgos:
Vía aérea principal permeable. Traqueal con morfología en "vaina de sable". Engrosamiento leve difuso de las paredes bronquiales y leve dilatación bronquial en los lóbulos inferiores. No se observa condensaciones. Pequeños nódulos pulmonares bilaterales predominantemente periféricos, los mayores de 7 mm en los lóbulos inferiores, sin variaciones. No han aparecido otros nódulos. Opacidad focal mal definida que determina leve retracción pleural en el segmento basal posterior del lóbulo inferior izquierdo, también sin cambios. Mínimo enfisema centrolobulillar. No se observa derrame pleural. Grandes vasos mediastínicos permeables y de calibre conservado. Calcificaciones parietales aórticas y troncos supraaórticos. Corazón de tamaño normal, sin derrame pericárdico. Calcificaciones coronarias. Pequeña hernia hiatal por deslizamiento, con fondo gástrico ascendido al tórax. Esqueleto torácico sin lesiones de aspecto agresivo.

Impresión diagnóstica:
Pequeños nódulos pulmonares bilaterales, de naturaleza indeterminada, estables. Hernia hiatal. Ateromatosis aortocoronaria. Escasas bronquiectasias en lóbulos inferiores.